TOMOGRAFÍA COMPUTADA DE TÓRAX

DESCRIPCIÓN DE HALLAZGOS:
Examen técnicamente adecuado, con buena opacificación de la arteria pulmonar y sus ramas. No se observan defectos de llene en el árbol arterial pulmonar compatibles con trombos. Tronco de la arteria pulmonar de 23 mm de diámetro. Cámaras cardiacas de tamaño conservado, con relación VD/VI < 1. Grandes vasos mediastínicos sin alteraciones. No se observan linfonodos mediastínicos aumentados de tamaño. Árbol traqueo-bronquial principal permeable. Pulmones levemente hipoinsuflados, sin imágenes de condensación. Pequeño nódulo de 5mm, triangular, del segmento basal anterior del LID (imagen 219), con aspecto de linfonodo intrapulmonar. Nódulo de 3 mm en el LII (imagen 231). Esqueleto torácico sin lesiones traumáticas ni infiltrativas evidentes. Incurvación escoliótica de convexidad derecha e hipercifosis de la columna dorsal.

IMPRESIÓN:
Examen sin evidencias de tromboembolia pulmonar. Pequeño nódulo pulmonar de naturaleza indeterminada